Tomografía computada de tórax

Hallazgos:
Tráquea y bronquios principales permeables. Leve engrosamiento bronquial y algunas imágenes de impactación mucosa en bronquios distales. No se observa condensación ni nódulos pulmonares sospechosos. Fina cisura accesoria en el lóbulo superior izquierdo, como variante anatómica. Leve enfisema paraseptal y centroacinar de predominio en lóbulos superiores. No se observa derrame pleural ni pericárdico. Grandes vasos mediastínicos de calibre y trayecto normales. Placas calcificadas en aorta ascendente, arco y porción descendente y en tronco braquiocefálico derecho. Corazón de tamaño normal. Calcificaciones coronarias. No se observa adenopatías mediastínicas ni axilares. Esqueleto torácico sin lesiones de aspecto infiltrativo. Secuelas traumáticas en arcos costales anteriores derechos. Acentuada dilatación de la vía biliar intra y extrahepática y una lesión renal izquierda con densidad agua de aspecto quístico. Nódulo suprarrenal derecho, con densidad de en promedio -12 UH.

Impresión:
Leve enfisema pulmonar. Ateromatosis aortocoronaria. Severa dilatación de vía biliar intra y extrahepática, concordante con diagnóstico de referencia. Nódulo suprarrenal derecho con caracteres de adenoma.